TC de tórax
Descripción de hallazgos: Árbol tráqueo-bronquial principal permeable. Grandes vasos mediastínicos de trayecto y calibre normal. Abundantes placas calcificadas en las paredes aorticas y territorio de arterias coronarias. Pulmones bien insuflados, sin imágenes de condensación ni nódulos. No se observa derrame pleural. Adenopatía subcarinal de 15 mm en el eje menor Corazón de tamaño normal.
Impresión: Control de ca de colon. ,Adenopatía mediastínica subcarinal. Ateromatosis calcica aortica y coronaria.